Tomografía computada de tórax

Hallazgos:
Árbol tráqueo-bronquial principal permeable. Grandes vasos mediastínicos de trayecto y calibre normal. Pulmones bien insuflados, sin sombras de condensación ni nódulos. Finas bandas atelectasicas en lobulo medio, língula y lobulos inferiores. No se observa derrame pleural. No se observa linfonodos mediastínicos aumentados de tamaño. Corazón de tamaño normal. Hernia diafragmática posterior izquierda con contenido adiposo. Aerobilia.

Impresión:
Hernia diafragmática posterior izquierda. Aerobilia.